Tomografía computada de tórax

Hallazgos:
Artefactos de movimiento. Adecuado contraste de arteria pulmonar y ramas principales. Defectos de llene en ramas arteriales pulmonares para los segmentos basal posterior y basal lateral del lóbulo inferior derecho compatibles con trombos. Tronco de la arteria pulmonar de calibre normal, mide 23 mm. Corazón de tamaño conservado, con relación ventrículo derecho-ventrículo izquierdo menor a 1. Aorta torácica de calibre normal. Linfonodos mediastínicos de tamaño normal. Linfonodos hiliares bilaterales de hasta 10 mm. Vía aérea principal permeable. No se observa imágenes de condensación. Fenómenos atelectásicos en los lóbulos inferiores. No se observa derrame pleural ni neumotórax. Pequeña hernia hiatal por deslizamiento.

Impresión diagnóstica:
Tromboembolismo pulmonar segmentario derecho sin signos de sobre carga ventricular.